Hallazgos: Se observa importante disminución del componente del relleno alveolar que comprometía difusamente el pulmón derecho. Actualmente persisten áreas de atenuación en vidrio esmerilado y pequeños focos de condensación de distribución peribronco vascular en el segmento superior del lóbulo inferior derecho y segmentos basales de este lóbulo. En el segmento basal posterior del lóbulo inferior izquierdo ha aparecido un foco de condensación de distribución peribroncovascular. Se ha instalado un drenaje pleural a derecha con desaparición del derrame pleural, observándose solo un pequeño neumotórax laminar anterior. A izquierda se ha retirado el drenaje pleural anterior y apical. El derrame pleural izquierdo también ha disminuido. Silueta cardíaca sin cambios. En la periferia del segmento anterior del lóbulo superior derecho aparecieron dos pequeñas formaciones quísticas con contenido aéreo que no estaban presentes en las tomográficas computadas previas y que pudieran corresponder a manifestación de barotrauma. En este pulmón también se observa algunas bronquiolectasias por tracción en áreas de atenuación en vidrio esmerilado, lo que puede indicar algún grado de fibrosis.